Tomografía computada de tórax
Hallazgos: Pulmones poco insuflados, atelectasia planas en ambas bases pulmonares. Nódulo alargado de 4 mm en lóbulo superior derecho (imagen 59). Corazón y vasos mediastínicos de calibre y trayecto normal, moderada calcificación de la aorta y arterias coronarias. No se demostró adenopatía mediastínica. En la mama izquierda se observa un nódulo de 3 cm. No se demostró lesiones óseas destructivas.
Impresión: Ateromatosis aortocoronaria a placas calcificadas. Atelectasias bibasales. Nódulo mamario izquierdo, a caracterizar Dirigidamente. Nódulo pulmonar indeterminado.